TC de tórax

Hallazgos:
Árbol traqueo bronquial principal permeable. No se observan imágenes de condensación ni nódulos. Atelectasias subsegmentarias, basales izquierdas. Escaso enfisema centrolobulillar en lóbulos superiores. Corazón de tamaño normal. Grandes vasos mediastínicos de calibre y trayecto conservado. Reservorio de quimioterapia sobre el músculo pectoral mayor izquierdo y catéter venoso con extremo distal en vena cava superior. No se demostró adenopatías mediastínicas. Lesión mixta del cuerpo vertebral T7, asociada a una fractura estabilizada con tornillos interpedunculares y barras de fijaciones en columna dorsal media. Lesión ósea de aspecto infiltrativa que compromete la mitad izquierda del manubrio esternal, con componente de partes blandas. Lesión mal delimitada del quinto arco costal derecho, con componente de partes blandas..

Impresión:
Múltiples lesiones óseas compatible con implantes secundarios.